Hallazgos: Se obtiene contraste adecuado de la arteria pulmonar y sus ramas. Dilatación del tronco de la arteria pulmonar (3.6 cm). No se observa defecto de llene sugerente de trombo. No se observa dilatación de arterias bronquiales. Derrame pleural bilateral de leve a moderada cuantía. Derrame pericárdico de leve cuantía. Cámaras cardiacas aumentadas de tamaño a expensas de ventrículo y aurícula izquierda fundamentalmente. Escasas calcificaciones en paredes aórticas y en territorio de arteria coronaria. No se observan patrón de alteración en mosaico. Árbol tráqueo bronquial principal permeable. Escasos septos engrosados y signos de edema peri bronco vascular. Fracturas costales antiguas.
Impresión: Signos sugerentes de hipertensión pulmonar. Signos de hipertensión pulmonar. Signos sugerentes de congestión pulmonar secundaria a falla cardíaca.